Hallazgos:
Vía aérea traqueo bronqueal permeable. Nódulo sólido en LID de 5 mm. (img. 123). Superficies pleurales y pericárdicas sin alteraciones. Corazón de tamaño normal. Grandes vasos mediastínicos de tamaño y calibre conservados. El tronco de la arteria pulmonar mide 23 mm. y la aorta ascendente mide 33 mm. Calcificaciones en paredes de arco aórtico. No se observan linfonodos mediastínicos mayores a 10 mm. Esqueleto torácico sin lesiones destructivas. Catéter subclavio izquierdo con extremo distal en tronco venoso braquiocefálico.

Impresión:
Nódulo Sólido en LID de naturaleza indeterminada.